Tomografía computada de tórax
Hallazgos: Vía aérea central permeable. Tubo endotraqueal y traqueostomía bien posicionados. Contenido denso lineal endoluminal en traquea distal y bronquios fuentes. ¿desprendimiento de la mucosa? Persiste extenso neumotórax bilateral de leve menor cuantía que en examen del 19 de mayo de 2013. Dos tubos pleurales a derecha y dos a izquierda, uno de ellos en el extremo superior del espacio pleural y otro hacia posterior. Focos de condensación en lóbulo inferior derecho, lóbulo superior izquierdo y língula. Persisten numerosas imágenes quísticas alargadas en ambos campos pulmonares de predominio en los segmentos anteriores. No se observa derrame pleural. Grandes vasos mediastínicos de trayecto y calibre conservados. Catéter venoso yugular derecho con extremo en aurícula derecha. Corazón de tamaño normal. Linfonodos mediastínicos y cervicales aumentados de tamaño, sin cambios. Sonda enteral con extremo en esófago distal.
Impresión diagnóstica: Extenso neumotórax bilateral en tratamiento, de leve menor cuantía que en examen previo. Focos de condensación pulmonares bilaterales. Múltiples imágenes quísticas aéreas pulmonares bilaterales, probablemente secundarias a barotrauma. Sonda enteral con extremo en extremo en esófago distal.